Informe de TC de tórax

Descripción de hallazgos:
Árbol tráqueo bronquial principal permeable. No se observan focos de condensación. Bandas atelectásicas en lóbulos inferiores y língula. Nódulos pulmonares de 5 mm en segmentos basal lateral y basal posterior del lóbulo inferior derecho y de 4 mm en el segmento basal posterior del lóbulo inferior izquierdo. No se observa derrame pleural ni neumotórax. Grandes vasos mediastínicos de trayecto y calibre normales. Corazón de tamaño normal. No se observa derrame pericárdico. Linfonodos mediastínicos de tamaño normal. Linfonodos retrocrurales derechos de hasta 6 mm.

Impresión:
Nódulos pulmonares bilaterales de naturaleza indeterminada. Linfonodos retrocrurales derechos levemente aumentados de tamaño.